Tomografía computada de tórax
Hallazgos: Árbol traqueo-bronquial principal permeable. Secreciones traqueales. Leve engrosamiento bronquial difuso. La lesión nodular mal definida que rodea parcialmente al bronquio lobar para el lóbulo inferior derecho se observa de significativo menor tamaño, en control actual mide 14mm (antes de 27mm). También se aprecia disminución de la estenosis que comprometía las ramas bronquiales para los segmentos superior y basal posterior del lóbulo inferior derecho, ya no identificando la banda atelectásica del LID secundaria a la estenosis. No se observan imágenes de condensación. Han aumentado de las opacidades en vidrio esmerilado bilaterales, algo mayores en lóbulos superiores. Bandas pleuroparenquimatosas subpleurales en el aspecto anterior del lóbulo superior derecho y lóbulo medio, asociado a bronquiectasias por tracción, de aspecto post actínico. Atelectasias del lóbulo superior izquierdo y lóbulo medio sin cambios significativos. Banda parenquimatosa apical derecha de aspecto residual. Pequeño nódulo sólido en el segmento basal posterior del LID de 3 mm (imagen 201), no visible en estudio previo posiblemente por la banda atelectásica. Los nódulos subpleurales de hasta 5 mm no muestran cambios. Pequeños nódulos calcificados benignos. Superficies pleurales y pericardio sin alteraciones. Corazón de tamaño normal. Grandes vasos mediastínicos de calibre y trayecto conservados. Ya no se observan linfonodos mediastínicos mayores de 10 mm. En particular la adenopatía mediastínica paratraqueal inferior derecha de carácter hipermetabólica en el PET TC se observa de menor tamaño, actualmente mide 8 mm. Persistencia de las adenopatías hiliares bilaterales, las cual también han disminuido de tamaño, miden hasta 14 mm en su eje axial menor. Esqueleto torácico sin lesiones de aspecto infiltrativo evidentes. Acuñamiento anterior del cuerpo vertebral de T6 y fractura de la plataforma superior de T7, sin cambios. Cambios posquirúrgicos adyacentes de mastectomía derecha.
Impresión: Disminución significativa de tamaño de la lesión nodular del LID conocida . Dado su evolución y morfología actual impresiona corresponder a adenopatía. Disminución de tamaño de las adenopatías mediastínica e hiliares bilaterales. Pequeño nódulo pulmonar en LID, indeterminado. Han aumentado las opacidades en vidrio esmerilado bilaterales . Correlacionar con antecedentes clínicos (¿inflamatorio? ¿quimioterapia, terapia biológica?). Cambios post actínicos pulmonares derechos.